TC DE TÓRAX
HALLAZGOS: Vía aérea principal permeable. No se observan focos de condensación. Densidades reticulares perifericas sublpleurales asociadas a pequeñas imágenes quísticas de pared fina. No se observan nódulos pulmonares mayores a 4 mm. Opacidades en banda y lineales de aspecto atelectásico bibasales. No se observa derrame pleural ni neumotórax. Silueta cardiaca de tamaño normal. Aorta y arteria pulmonar de trayecto y calibre normal. Placa de ateroma calcificada en aorta descendente y coronarias. No se observan linfonodos mayores a 10 mm. Linfonodos calcificados pretraqueales e hiliares derechos. Cambios degenerativos de columna dorsal, no se observan lesiones óseas de aspecto agresivo.
IMPRESIÓN DIAGNÓSTICA: Examen sin evidencia de compromiso intratoracico de su patología de base. Las opacidades reticulares subpleurales pueden estar en contexto del pulmon senil, hallazgos asociados a la edad.